Informe de TC de tórax

Hallazgos:
Árbol traqueo-bronquial principal permeable. Tubo traqueal ubicado a 25 mm de la carina. Mínimas opacidades en vidrio esmerilado del lóbulo medio y lóbulo superior izquierdo, sin cambios significativos. Persiste derrame pleural bilateral, loculado, de leve menor cuantía a derecha y similar cuantía a izquierda Atelectasias basales. Corazón de tamaño normal. No se observa derrame pericárdico. Grandes vasos mediastínicos de trayecto y calibre normal. Calcificaciones parietales aorticas. Defecto de llene central en vena yugular derecha, que podría corresponder a trombo o bien artefacto de flujo, complementar con ultrasonido doppler. No se observa linfonodos mediastínicos aumentados de tamaño. Esqueleto torácico sin lesiones traumáticas o destructivas. Vía venosa central subclavia izquierda con extremo distal en vena cava superior. Sonda enteral visible hasta duodeno.

Impresión:
Moderado derrame pleural bilateral loculado, de leve menor cuantía a derecha y similar cuantía a izquierda. Sospecha de trombo en vena yugular derecha. Ateromatosis aórtica.